Descripción de hallazgos:
Examen técnicamente adecuado, con buena opacificación de la arteria pulmonar y sus ramas. Tronco de la arteria pulmonar de 27mm de diámetro, y presenta un gran defecto de llene central de márgenes irregulares, que se extiende caudalmente a las cavidades derechas y a vena cava inferior, y aparentemente a vena suprahepática media, observando en cortes más tardíos signos de daño hepático crónico y lesiones focales hepáticas, destacando lesiones hipervasculares. Las ramas principales , lobares y segmentarias de la arteria pulmonar se opacifican adecuadamente y no se observan defectos de llene endoluminal que sugieran trombos. Corazón de tamaño normal.Relación VD/VI es mayor a 1. Glándula tiroides aumentada de tamaño en forma difusa, a expensas de nódulos hipodensos confluentes parcialmente definidos. No se observan linfonodos mediastínicos aumentados de tamaño. Masa hipodensa de retrocrural derecha de 40mm. Múltiples nódulos y masas pulmonares bilaterales, la mayor de ellas de densidad homogénea, se ubica hacia los segmentos posteriores del pulmón izquierdo y mide hasta 94mm de diámetro mayor. Árbol traqueo-bronquial principal permeable. En región subescapular de pared toráxico izquierda se identifican dos masas de 26 y 32mm; esta última penetra la pared y se extiende hasta la superficie pleural visceral adyacente.

Impresión:
Gran defecto de llene en tronco de arteria pulmonar, con extensión a caudal, posiblemente de origen neoplásico, observando signos de DHC asociado a HCC.Hallazgos sugerentes de compromiso secundario en las localizaciones descritas.Signos de sobrecarga ventricular derecha.Aumento de tamaño tiroídeo.